Hallazgos:
Árbol tráqueo bronquial principal permeable. Nódulo sólido de 3 mm ubicado en segmento basal posterior del lóbulo inferior izquierdo (imagen 115). Bronquiectasia quística aislada en el segmento basal posterior del lóbulo inferior izquierdo. Corazón de tamaño normal. Grandes vasos mediastínicos son de tamaño y trayecto conservado. Ateromatosis aórtica. Linfonodos mediastínicos e hiliares calcificados . Linfonodos mediastínicos paratraqueales, aortopulmonares y prevasculares, menores de 10 mm en el eje menor.. Esqueleto óseo con lesiones degenerativas dorsales.

Impresión diagnóstica:
Nódulo sólido en lóbulo inferior izquierdo de naturaleza indeterminada.